Tomografía computada de tórax

Hallazgos:
Lobectomía inferior izquierda Escasas imágenes de enfisema. El pequeño nódulo de 3 mm. ubicado en el segmento superior del lóbulo inferior derecho y el nódulo de 5 mm. ubicado en lóbulo superior izquierdo no presentan cambios de morfología ni tamaño. No han aparecido otros nódulos. No se observan focos de condensación ni signos de compromiso intersticial. Superficies pleurales normales, sin derrame. Ateromatosis aórtica. Corazón de tamaño normal. No se observan linfonodos hiliares o mediastínicos aumentados de tamaño. Catéter de quimioterapia en vena cava superior

Impresión:
Control de Ca de colon operado. Nódulos pulmonares sin cambios al comparar con estudios previos.